HALLAZGOS: Vía aérea principal permeable. Focos de condensación periféricos, engrosamiento septal y retracciones pleuroparenquimatosas bilaterales, simétricas en lóbulos superiores y segmento superior de lóbulos inferiores, sin cambios desde 2015. No han aparecido nódulos. Superficies pleurales y pericardio sin alteraciones. Grandes vasos mediastínicos de calibre conservado. Persiste dilatación de arterias bronquiales hasta 3 mm. Placas de ateroma parietales aórticas no calcificadas. Corazón de tamaño normal. No se observan linfonodos aumentados de tamaño. Pequeña hernia diafragmática posterior izquierda de contenido adiposo. Lesión esclerótica del cuerpo vertebral de T2 de similar tamaño. Se ha retirado catéter de quimioterapia.
IMPRESIÓN: Sin evidencia de diseminación torácica. Compromiso pleuroparenquimatoso bilateral sugerente de fibroelastosis pleuropulmonar, sin cambios. Dilatación de arterias bronquiales.